Informe de TC de tórax
Hallazgos: Vía aérea central principal permeable. Disminución de tamaño y número de nódulos y pequeños focos de condensación bilaterales. Algunos de ellos presentan cavitación central, como el foco ubicado en el segmento anterior del LSI (imagen 76). El foco de condensación ubicado en la língula ha aumentado de tamaño y se encuentra rodeado de un halo en vidrio esmerilado. Se mantienen similares los nódulos con patrón de calcificación benigno. Resolución del engrosamiento septal liso bilateral, persistiendo sólo tenue vidrio esmerilado central bilateral y algunos nodulillos centroacinares. No observo derrame pleural ni neumotórax. Corazón de tamaño normal. Similar leve derrame pericárdico. Grandes vasos mediastínicos de calibre y trayecto normal. Algunas placas parietales calcificadas en aorta, vasos supraaórticos y coronarios. No han aparecido linfonodos mediastínicos mayores de 10 mm. Lesiones escleróticas en cuerpos vertebrales dorsales sin cambios. Bocio multinodular sin cambios. Vía venosa central derecha con extremo distal del catéter en vena cava superior.
Impresión: Aumento de tamaño de la condensación lingular. Disminución significativa de los focos nodulares bilaterales, con cavitación en algunos de ellos. Resolución del derrame pleural y del compromiso intersticial pulmonar. Resto sin cambios.